Informe de TC de tórax
Descripción de hallazgos: Artefacto de movimiento respiratorio y adquisición en espiración, que limita la evaluación del examen. Tráquea y bronquios principales permeables. Pulmones marcadamente hipoinsuflados con condensación y atelectasia del lóbulo inferior derecho, casi completa del lóbulo inferior izquierdo y del segmento lateral del lóbulo medio. No se identifica imagen de condensación. Leve derrame pleural bilateral algo mayor a derecha. No se aprecia neumotórax. Corazón de tamaño normal. Grandes vasos mediastínicos de trayecto y calibre conservado. Linfonodos mediastínicos levemente aumentados de tamaño hasta 12 mm. Esqueleto torácico sin lesiones traumáticas ni aspecto agresivo. Catéter venoso central derecho con extremo distal en aurícula derecha. Sonda enteral con extremo distal infradiafragmático. Esteatosis hepática y signos de daño hepático crónico asociado a ascitis moderada y esplenomegalia. Signos de edema del tejido adiposo subcutáneo de la pared toracoabdominal.
Impresión diagnóstica: Atelectasia y condensación de lóbulos inferiores y lóbulo medio. Leve derrame pleural bilateral. Linfonodos mediastínicos levemente aumentados de tamaño.